Tomografía computada de tórax
Hallazgos: Las imágenes de trombos en ramas centrales y segmentarias de ambos pulmones no han variado significativamente con respecto a tomografía previa. El derrame pleural derecho no ha cambiado significativamente en cantidad, sin embargo han aparecido imágenes hiperdensas espontáneamente compatibles con coágulos. Condensación de ambos lóbulos inferiores lo que puede corresponder a fenómenos de atelectasia pasiva secundarios al derrame pleural en el lado derecho o focos neumónicos. Cámaras cardiacas sin cambios significativos. Relación ventrículo derecho-ventrículo izquierdo menor a uno. No se observa derrame pericárdico.
Impresión diagnóstica: Tromboembolismo pulmonar sin variaciones. Hemotórax derecho.